TOMOGRAFÍA COMPUTADA DE TÓRAX

HALLAZGOS:
Árbol traqueobronquial principal permeable, engrosamiento difuso de las paredes bronquiales. Parénquima pulmonar levemente hiperinsuflados, presentando moderado enfisema de distribución preferente centrolobulillar - Paraseptal y predominio lóbulos superiores. Fenómenos hipoventilatorio basales que se revierte en prono. No se demostró áreas de panalización. Corazón y grandes vasos mediastínicos de calibre y trayecto normal, no observo adenopatías mediastínicas. Ateromatosis cálcica del arco aórtico no complicada, calcificación leve de coronarias. Como variante hay un puente óseo entre los arcos posteriores de la quinta y sexta costillas derechas.

IMPRESIÓN:
Moderado enfisema pulmonar. Ateromatosis cálcica aortocoronaria.